TC de tórax
Hallazgos: Vía aérea principal permeable. Numerosos focos de vidrio esmerilado peribroncovasculares y periféricos que comprometen todos los lóbulos pulmonares, algunos de ellos de morfología redondeada. No se observan nódulos pulmonares de aspecto sospechoso. No se identifica derrame pleural. Grandes vasos mediastínicos de trayecto y calibre normal. Corazón de tamaño normal, no se observa derrame pericárdico. Linfonodos mediastínicos de tamaño normal. Esteatosis hepática.
Impresión: Hallazgos muy sugerentes de neumonía COVID 19. Esteatosis hepática.